Informe de TC de tórax

Hallazgos:
Árbol traqueo-bronquial principal permeable. Bronquiectasias cilíndricas bilaterales, de similar magnitud y distribución respecto a estudio previo. No se observa focos de condensación, derrame pleural ni neumotórax. Patrón en mosaico de perfusión pulmonar bilateral compatible con atrapamiento aéreo, sin cambios. Atelectasias subsegmentarias bibasales y del lóbulo medio sin variación. Nódulo subsólido mixto de 11 mm en el segmento basal lateral del LID, con componente sólido de 8 mm, de márgenes espiculados, sin cambios (imagen 286). También sin variación significativa el pequeño nódulo en vidrio esmerilado de 4 mm en segmento basal posterior del mismo lóbulo. Ateromatosis aorto-coronaria sin cambios. Linfonodos mediastínicos e hiliares calcificados sin cambios. No se observan linfonodos mayores de 10 mm. Resto del estudio sin cambios.

Impresión:
Nódulo subsólido mixto persistente con componente sólido mayor de 6 mm en LID, sospechoso de lesión neoplásica. Bronquiectasias bilaterales y signos de bronquiolitis constrictiva sin variación significativa. Ateromatosis aorto-coronaria. Resto del estudio sin cambios.